Tomografía computada de tórax
Descripción de hallazgos: Vía aérea central permeable, con tubo de ventilación con extremo distal a 27 mm de la carina y abundantes secreciones en tráquea distal. Engrosamiento d ela sparedes bronquiales e imágenes de impactaciones mucosas distales. Focos de ocndensación-atelectasia en ambos lóbulos inferiores Persisten los nódulos centrolobulillares en el segmento posterior del lóbulo superior derecho, siendo los tres nódulos previamente descritos actualmente parcialmente confluentes de aproximadamente 14 mm, con el aspecto de impactaciones mucosas. (imagen 118). Tambien persiste uno d elos nódulos menor de 3 mm en el segmento apico posterior del lóbulo superior izquierdo (imagen 82). Mínimo enfisema centrolobulillar, sin cambios. Superficies pleurales y pericardio sin alteraciones. No se observa derrame. Corazón de tamaño normal. Válvula mitral protésica. Grandes vasos mediastínicos de calibre y trayecto normales. Ateromatosis de arterias coronarias, aorta y troncos supraórticos. No se identifican adenopatías mediastínicas, tampoco lesiones óseas traumáticas ni destructivas. Suturas de esternotomía continuas.
Impresión diagnóstica: Focos de condensación atelectasia bibasales. Considerar aspiración. Signos de enfermedad de la vía aérea pequeña con bronquiolitis infecciosa en LSD, engrosamiento de las paredes bronquiales e impactaciones mucosas distales. Nódulos pulmonares bilaterales, de naturaleza indeterminada. Resto sin cambios significativos.